Informe de TC de tórax

Descripción de hallazgos:
Se cuenta angio TAC del 19.06.2010 para comparar. Signos de neumonectomía derecha, con ascenso diafragmático y del lóbulo hepático derecho, con contenido líquido a nivel del ápice, de similares características que en examen previo. Árbol tráqueo bronquial principal permeable, existe amputación quirúrgica del bronquio principal derecho, con suturas metálicas en su extremo. Los segmentos bronquiales izquierdos se observan permeables. Se logra adecuada opacificación de la arteria pulmonar, la que es de calibre normal a nivel de su tronco principal (24 mm.) Persiste el defecto de llene de la rama principal derecha, actualmente de menor tamaño, y ya no son evidentes los defectos descritos a nivel de la língula y en los segmentos basales del lóbulo inferior izquierdo. Pulmón izquierdo moderadamente insuflado, con áreas de opacidad en vidrio esmerilado en su aspecto posterior, asociado a moderado derrame pleural a izquierdo, de mayor cuantía. No hay evidencias de neumotórax. Persisten adenopatías mediastínica, de ubicación paratraqueal, prevascular, paracardíaca, mamarias internas e interaorto cava, de similares características. Corazón de tamaño normal. Derrame pericardico leve. Persiste la imagen quística de 2,5 cm en cavidad pericárdica a nivel del ápex, sin cambios significativos. Leve cantidad de líquido libre intraabdominal periesplénico y en la corredera parietocolica derecha. Fracturas antiguas desplazadas del aspecto posterior de la sexta y séptima costilla derecha.

Impresión diagnóstica:
Examen sin evidencias de nuevos eventos de tromboembolismo pulmonar. Persiste el trombo de la rama pulmonar derecha de menor tamaño, y ya no se observan los trombos a nivel de língula ni segmentos basales del lóbulo inferior izquierdo. Adenopatías mediastínicas sin cambios significativos. Moderado derrame pleural a izquierda, de mayor cuantía que en examen previo. Leve derrame pericárdico. Ha aparecido leve cantidad de liquido libre intraabdominal.